TC DE TÓRAX
HALLAZGOS: Traquea y árbol bronquial del pulmón izquierdo permeable. Masa pulmonar de base pleural que ocupa gran parte del lóbulo superior derecho, invade 2ª y 3ª costillas, y pared toráxica ipsilateral. Esta masa tiene densidad heterogénea, con su centro hipodenso y algunas calcificaciones, se expande hasta la carina, obstruye completamente el lóbulo superior derecho y parece invadir el tejido adiposo del mediastino, conservando plano de clivaje con la vena cava superior. Adenopatías prevasculares, paratraqueales derechas, paraesofágicas e hiliares a derecha de hasta 13mm. Adenopatía retrocrural derecha de 10 mm. Grandes vasos mediastínicos de trayecto y calibre normal. Ateromatosis cálcica del arco aórtico. No se observa derrame pleural. Corazón de tamaño normal. Nódulo hepático hipodenso de 3 cm de diámetro en el lóbulo derecho.
IMPRESIÓN: Masa pulmonar derecha de aspecto neoplásico que invade la pared toráxica y alcanza hasta el nivel de la carina. Adenopatías mediastínicas e hiliares ipsilaterales. Ateromatosis cálcica aórtica.